Informe de TC de tórax
Hallazgos: Vía aérea principal permeable. Pulmones bien insuflados. No se observa focos de condensación. Nódulo calcificado en el segmento superior de la língula (imagen 124), benigno. No se observa nódulos de morfología sospechosa. Superficies pleurales y pericardio sin alteraciones. Corazón de tamaño normal. Grandes vasos mediastínicos de trayecto y calibre normal. No se observa linfonodos mediastínicos aumentados de tamaño. Esqueleto torácico sin lesiones traumáticas ni infiltrativas.
Impresión diagnóstica: Examen sin signos de diseminación intratorácica de su primario conocido.